Hallazgos: Árbol traqueo-bronquial principal permeable, con leve engrosamiento de la pared bronquial de los lóbulos inferiores. Pulmones sin imágenes de condensación ni nódulos. Opacidades reticulares subpleurales bilaterales de predominio en lóbulos inferiores, asociado a algunas bronquiolectasias por tracción, engrosamiento septal y vidrio esmerilado. No se observa panalización. Superficies pleurales y pericardio sin alteraciones. Corazón de tamaño normal. Grandes vasos mediastínicos de trayecto y calibre normales. Ateromatosis cálcica aórtica y de vasos supraaórticos. Algunos linfonodos paraaórticos e infracarinales de tamaño menor a 10 mm. No se observa lesiones óseas infiltrativas. Reservorio de quimioterapia en hemitórax izquierdo con extremo distal del catéter en vena cava superior.
Impresión: Examen sin evidencia de diseminación intratorácica de primario conocido. Enfermedad pulmonar difusa, con algunos elementos de fibrosis, con patrón de probable UIP. Ateromatosis aórtica y supraaórtica.